Informe de TC de tórax
Hallazgos: Árbol traqueobronquial principal permeable, con algunas secreciones en la traquea. Múltiples focos de condensación de distribución periférica, algunos con morfología redondeada y confluentes, asociado a algunos focos en vidrio esmerilado, que comprometen todos los lóbulos pulmonares, con mayor compromiso del lóbulo superior izquierdo. Superficies pleurales y pericardio sin alteraciones. Corazón de tamaño normal. Grandes vasos mediastínicos de trayecto de calibre normal. No se identifican linfonodos mediastínicos mayores de 10 mm. No se observan lesiones óseas de aspecto todo agresivo. En los segmentos visibles del abdomen destaca bazo aumentado de tamaño de hasta 14 cm.
Impresión: Neumonia multifocal, con patrón sugerente de COVID-19. Esplenomegalia.